INFORME DE TC DE TÓRAX

HALLAZGOS:
Se observa vía venosa central yugular derecha, con extremo distal en vena cava superior. Árbol traqueo-bronquial principal permeable. Leve cantidad de secreciones traqueales. En el aspecto posterolateral derecho del cartílago cricoides se observa pequeña burbuja aérea de 7 mm, sin colecciones adyacentes. Persiste derrame pleural moderado bilateral mayor a derecha, con atelectasia pasiva del lóbulo inferior derecho y parcial del lóbulo inferior izquierdo y lóbulo medio, con respecto a estudio previo. No se observan nodulos sospechosos. Grandes vasos mediastínicos sin alteraciones. Linfonodos mediastínicos de tamaño normal. Corazón de tamaño normal

IMPRESIÓN DIAGNÓSTICA:
Derrame pleural bilateral moderado, asociado a atelectasia pasiva de segmentos pulmonares, sin mayores cambios respecto a estudio del 24-05-2013. Pequeña burbuja aérea en el aspecto posterolateral derecho del cartílago cricoides, de etiología indeterminada.